Informe de TC de tórax

Descripción de hallazgos:
Vía aérea principal permeable. La pequeña opacidad focal de relleno alveolar peribroncovascular del lóbulo inferior derecho se aprecia de leve menor tamaño, mide 7mm. También persiste otra pequeña en el segmento superior del lóbulo inferior derecho, que también ha disminuido de tamaño. El resto de las opacidades nodulares peribroncovasculares sólidas que se controlan, actualmente se han resuelto o corresponden sólo a tenues opacidades nodulares en vidrio esmerilado. Se ha resuelto el engrosamiento septal liso y vidrio esmerilado peribroncovascular bilateral. Ya no se observa derrame pleural. Catéter central izquierdo con extremo distal insinuado en aurícula derecha. Grandes vasos mediastínicos de calibre normal. Corazón de tamaño normal. Mínima cantidad de líquido pericárdico. No se observan adenopatías. Esqueleto torácico sin lesiones de carácter agresivo.

Impresión:
Significativa resolución del tamaño y número de los nódulos pulmonares bilaterales, actualmente la mayoría son en vidrio esmerilado. Resolución del engrosamiento septal y del derrame pleural bilateral. Resto del estudio sin nuevos hallazgos.